Informe de TC de tórax

Descripción de hallazgos:
Reservorio de quimioterapia en región pectoral derecha, con extremo distal en vena cava superior. Tráquea y bronquios principales permeables, de calibre normal. Sin condensación, nódulos, derrame pleural ni neumotórax. No se observa linfonodos mediastínicos mayores de 10 mm. Corazón de tamaño normal. Sin derrame pericárdico. Grandes vasos mediastínicos de trayecto y calibre normal. Ateromatosis parcialmente calcificada en aorta. Cambios degenerativos leves de columna vertebral. Esqueleto torácico sin lesiones infiltrativas. Sin nódulos ni masas en anastomosis esófago-enteral.

Impresión:
Estudio sin signos de diseminación de primario conocido. Ateromatosis aórtica.